TOMOGRAFÍA COMPUTADA DE TÓRAX
HALLAZGOS: Examen técnicamente adecuado, con buena opacificación de la arteria pulmonar y sus ramas. Persisten los múltiples defectos de llene compatibles con trombos en la rama para el segmento anterior del LSD, arteria interlobar derecha, extendiéndose hacia las lobares media e inferior y rama para el segmento lingular inferior. Han aparecido defectos de llene centrales en las arterias segmentarias para los segmentos basal anterior del lóbulo inferior derecho y basal posterior del lóbulo inferior izquierdo. Tronco de la arteria pulmonar de 26 mm de diámetro. Cámaras cardiacas de tamaño conservado, con relación VD/VI < 1. Grandes vasos mediastínicos sin alteraciones. No se observan linfonodos mediastínicos aumentados de tamaño. Superficies pleurales y pericardio sin alteraciones. Árbol traqueo-bronquial principal permeable. Pulmones adecuadamente insuflados, sin imágenes de condensación. Algunos nódulos centrolobulillares en el segmento superior del lóbulo inferior derecho. Esqueleto torácico sin lesiones.
IMPRESIÓN: Tromboembolismo pulmonar bilateral de aspecto reciente. Tromboembolismo pulmonar crónico bilateral. Escasa cantidad de nódulos centrolobulillares derechos que pueden estar en contexto inflamatorio infeccioso NOTA: Se notifica a [NOMBRE] enfermera de piso (hora: 12:44)